INFORME DE TC DE TÓRAX
DESCRIPCIÓN DE HALLAZGOS: Tubo endotraqueal con extremo distal a 63 mm de la carina traqueal. Ambos bronquios principales permeables, ocupación por material hipodenso de los bronquios del LID. Derrame pleural bilateral, mayor a derecha. Elevación del hemidiafragma derecho. Ambos pulmones disminuidos de volumen, con condensación/atelectasia de los lóbulos medio e inferior derecho y del aspecto posterior de los lóbulos superior derecho e inferior derecho. No se observan nódulos de aspecto sospechoso. Corazón de tamaño normal. No se observa derrame pericárdico. Grandes vasos mediastínicos de trayecto y calibre normales. Algunas placas calcificadas parietales aorticas aisladas. Catéteres venosos centrales derecho e izquierdo con extremos distales a insinuados en aurícula derecha. Linfonodos de hasta 8 mm paraaorticos, paratraqueales bilaterales, paraesofagicos y paracardiaco inferior. Tubo enteral con extremo distal en estomago. Esqueleto torácico sin lesiones óseas destructivas. Cambios degenerativos multisegmentarios de la columna dorsal.
IMPRESIÓN: Derrame pleural bilateral y condensación/atelectasia de los lóbulos medio e inferior derecho. Impactación mucosa en bronquios para LID. Elevación del hemidiafragma derecho.